Tomografía computada de tórax

Hallazgos:
Aorta de trayecto conservado. Medidas de la Aorta: Segmento Medida (mm) Anillo valvular aórtico 24 Porción sinusal 37 Unión sino-tubular 26 Aorta ascendente 40 Aorta ascendente distal 35 Arco aórtico transverso 25 Istmo 23 Válvulas aórticas gruesas y calcificadas. Tronco de la arteria pulmonar de calibre normal (24 mm). Corazón de tamaño normal. Linfonodos mediastínicos de tamaño normal. Receso pericárdico paratraqueal derecho. Superficies pleurales y pericardio sin alteraciones. Árbol traqueo-bronquial principal permeable. Pulmones adecuadamente insuflados, sin imágenes de condensación ni nódulos. Disminución difusa de los coeficientes de atenuación del hígado

Impresión diagnóstica:
Dilatación de aorta ascendente. Calcificación y aumento de grosor de los velos valvulares aórticos. Esteatosis hepatica difusa